Tomografía computada de tórax

Descripción de hallazgos:
Examen técnicamente adecuado, con buena opacificación de la arteria pulmonar y sus ramas. No se observan defectos de llene en el árbol arterial pulmonar compatibles con trombos. Tronco de la arteria pulmonar de 23mm de diámetro. Aumento de tamaño de cámaras cardiacas, principalmente aurícula izquierda. Relación VD/VI < 1. Grandes vasos mediastínicos de calibre normal. Múltiples placas ateromatosas cálcicas en aorta torácica. No se observan linfonodos mediastínicos aumentados de tamaño. No se observa derrame pleural ni pericárdico. Pulmones hipoinsuflados. Árbol traqueo-bronquial principal permeable. No se observan imágenes de condensación. Opacidades de aspecto atelectásico en ambas bases pulmonares. Nódulo de 4 mm en el lóbulo medio, sin cambios respecto a examen previo. Tiroides heterogénea, con nódulo tiroideo izquierdo de 6mm. Cambios degenerativos de columna dorsal. Fractura por aplastamiento parcial de T12. Signos de daño hepático crónico. Dilatación de la vía biliar de causa no evidente por este método.

Impresión:
Examen sin evidencias de tromboembolismo pulmonar. Pequeño nódulo tiroideo izquierdo. Resto del examen sin cambios significativos.